Tomografía computada de tórax

Antecedentes clínicos:
Neoplasia pulmonar derecha operada.

Hallazgos:
Lobectomía inferior derecha. No se observan focos de condensación o nódulos sospechosos. Opacidad nodular en vidrio esmerilado en el lóbulo superior izquierdo, sin cambios en los controles (imagen 93). No se observan o otros nódulos. Superficies pleurales normales, sin derrame. Aorta torácica y arteria pulmonar de calibre conservado. Corazón de tamaño normal. No se observan adenopatías mediastínicas o hiliares. Estructura ósea sin lesiones.

Impresión:
Lobectomía inferior derecha. Pequeña opacidad nodular en vidrio esmerilado en el lóbulo superior izquierdo, sin cambios. Su sugiere mantener en control.